Informe de TC de tórax

Hallazgos:
Tráquea y bronquios principales permeables. Escasas secreciones traqueobronquiales. Engrosamiento bronquial difuso bilateral leve. No se observa imágenes de condensación ni nódulos pulmonares sospechosos. La opacidad nodular de morfología poligonal del segmento medial del lóbulo medio de 3mm ( imagen 212) persiste sin cambios. Atelectasia parcial del lóbulo medio y bandas atelectásicas en lóbulo inferior izquierdo. Moderado enfisema centrolobulillar bilateral de predominio en los lóbulos superiores y leve enfisema paraseptal, que no ha progresado significativamente. Grandes vasos mediastínicos de calibre y trayecto conservado. Leve ateromatosis calcificada aórtica y de troncos supraaórticos. Han aparecido adenopatías hiliares izquierdas, las de mayor tamaño de 14 mm y otra de 15 x 24 mm, que comprimen la vena pulmonar superior derecho. Los restantes linfonodos mediastínicos miden menos de 10 mm. No se observa lesiones óseas infiltrativas ni destructivas en esqueleto torácico. Leves cambios degenerativos de la columna dorsal y quistes óseos subcondrales en la glenoides. Incidentalmente se observa quiste renal izquierdo de aspecto simple de 47 mm.

Impresión:
Se han agregado adenopatías hiliares izquierdas, de naturaleza indeterminada. Moderado enfisema pulmonar. Resto del estudio sin nuevos hallazgos.